Hallazgos: Árbol traqueobronquial principal permeable. Leve enfisema centrolobulillar y paraseptal sustancial de predominio apical. Algunos quistes enfisematosos agrupados en el segmento posterior del lóbulo superior derecho. No se identifican focos de condensación ni nódulos mayores de 3 mm. No se observa derrame pleural ni pericárdico. Corazón de tamaño normal. Grandes vasos mediastínicos de calibre normal. El tronco de la arteria pulmonar mide 23 mm. Linfonodos mediastínicos menores de 10 mm y pequeños linfonodos paraesofágicos de 5mm. Adenopatía en cadena mamaria izquierda de 5 mm y una axilar derecha de 11 mm, aunque esta última muestra su hilio graso conservado. Pequeña imagen lítica bien definida en el manubrio esternal, difícil de caracterizar en este estudio. Exostosis proyectada ente el cuarto cuerpo vertebral y el quinto cuerpo vertebral y su arco costal derechos, de aspecto no agresivo y que puede corresponder a pseudoartrosis de un puente óseo o entre osteofitos. Imagen esclerótica del 9º arco costal anterior derecho, con densidad mayor a 1300 UH y que puede corresponder a un foco de enostosis.
Impresión diagnóstica: Enfisema pulmonar. Adenopatía en cadena mamaria interna izquierda y axilar derecha, de naturaleza indeterminada. Lesión lítica en manubrio esternal, inespecífica.